TC DE TÓRAX

DESCRIPCIÓN DE HALLAZGOS:
Bandas atelectásicas en el pulmón derecho. Quistes residuales secuelares en regiones anteriores de ambos pulmones. Engrosamiento pleural post-pleurodesis. Líquido pleural y neumotórax derecho loculado hacia anterior que forma un nivel hidroaéreo. Neumotórax izquierdo loculado hacia anterior. Grandes vasos mediastínicos y corazón sin cambios. Pulmones bien insuflados, sin imágenes de condensación ni nódulos. No se observa linfonodos mediastínicos aumentados de tamaño.